TC de tórax
Hallazgos: Al comparar con examen previo han disminuido significativamente las opacidades en vidrio esmerilado que sugerían hemorragia alveolar, con persistencia mayor en las bases. Impresiona existir enfisema y una enfermedad intersticial subyacente que predomina en las bases, con algunos focos de fibrosis, de tal manera que el vidrio esmerilado presente posiblemente está en el contexto de la enfermedad intersticial. Foco de ocupación del espacio aéreo en el segmento superior del LID de 17 mm de morfología nodular. Ha disminuido el derrame pleural bilateral. Corazón y grandes vasos sin cambios. Signos de hipertensión pulmonar. Persiste derrame pericárdico moderado. No se identifican linfonodos mediastínicos aumentados de tamaño. Nódulo tiroideo derecho de 16 mm. Lesiones de aspecto quístico en ambos riñones de hasta 38 mm.
Impresión diagnóstica: Disminución del compromiso pulmonar al comparar con estudio previo. Enfisema pulmonar. Enfermedad pulmonar intersticial con elementos de fibrosis. Nódulo pulmonar derecho posiblemente de naturaleza inflamatoria. Disminución del derrame pleural bilateral. Signos de hipertensión pulmonar y derrame pericárdico.